TC de tórax

Hallazgos:
Árbol traqueo-bronquial principal permeable. Pulmones sin imágenes de condensación. Pequeños nódulos pulmonares de 3 mm en el segmento posterior del LSD y en el segmento superior del LII (imágenes 118 y 174). Superficies pleurales y pericardio sin alteraciones. Corazón aumentado difusamente de tamaño. Aorta torácica trayecto y calibre conservado. Aumento de calibre del tronco de la arteria pulmonar, mide 32 mm. No se observa linfonodos mediastínicos aumentados de tamaño. Esqueleto torácico sin lesiones destructivas ni infiltrativas evidentes.

Impresión diagnóstica:
Pequeños nódulos pulmonares, inespecíficos. Cardiomegalia. Aumento de calibre del tronco de la arteria pulmonar.